TOMOGRAFÍA COMPUTADA DE TÓRAX

HALLAZGOS:
Árbol traqueobronquial principal permeable No se observa focos de condensación ni nódulos. Disminución del derrame pleural bilateral, actualmente mayor a izquierda, el cual persiste moderado, de atenuación líquida, sin engrosamiento pleural. Las atelectasias basales presentan reexpansión parcial. En segmentos basales del lóbulo inferior izquierdo han aparecido algunas opacidades mal definidas en vidrio esmerilado peribroncovasculares. Leve engrosamiento del intersticio axial y periférico. No se observa derrame pericárdico. Corazón con leve aumento de tamaño del VI. Grandes vasos mediastínicos permeables, de calibre conservado. Adenopatías paratraqueales inferiores bilaterales de hasta 11 mm, no han variado significativamente de tamaño. No se identifican lesiones de aspecto infiltrativo en esqueleto torácico.

IMPRESIÓN:
Foco de vidrio esmerilado en el lóbulo inferior izquierdo, de aspecto inflamatorio. Derrame pleural bilateral de menor cuantía. Algunos signos de edema pulmonar. Adenopatías mediastínicas sin cambios.